TOMOGRAFÍA COMPUTADA DE TÓRAX
HALLAZGOS: Examen técnicamente adecuado, con buena opacificación de la arteria pulmonar y sus ramas. No se observan defectos de llene en el árbol arterial pulmonar compatibles con trombos. Dilatación del tronco de la arteria pulmonar, mide hasta 44 mm de diámetro. Corazón de tamaño aumentado, a expensas principalmente de las cavidades izquierdas, con una relación VD/VI < 1. Tenue calcificación en el anillo valvular mitral. Leve derrame pericárdico. El resto de los grandes vasos mediastínicos son de trayecto y calibre normales. Placas calcificadas en el arco aórtico y en la aorta descendente. Árbol traqueo-bronquial principal permeable. A nivel pulmonar se observa marcado engrosamiento intersticial peribroncovascular y bibasal, asociado a engrosamiento septal liso, a focos parcheados en vidrio esmerilado y a focos de atelectasia en ambos segmentos basales posteriores, junto a leve derrame pleural bilateral, mayor a derecha. Aumento de calibre de las arterias segmentarias en relación con el bronquio acompañante. Atelectasia parcial en el segmento medial del lóbulo medio que corresponde con la imagen de borramiento del contorno cardíaco derecho en la radiografía. Esqueleto torácico sin lesiones destructivas evidentes.
IMPRESIÓN: Examen sin evidencias de tromboembolismo pulmonar. Cardiomegalia. Dilatación de la arteria pulmonar que impresiona en contexto de hipertensión pulmonar. Signos de edema pulmonar agudo. Leve derrame pleural bilateral.